TC DE TÓRAX

DESCRIPCIÓN DE HALLAZGOS:
Árbol tráqueo-bronquial principal permeable. Grandes vasos mediastínicos de trayecto y calibre normal. Patrón reticular bilateral, de predominio basal y periférico. Se compara con tomografía computada previa, observándose disminución de la las opacidades en vidrio esmerilado pero aumento del compromiso fibrosos, evidenciado por bronquiectasias y bronquioloectasias por tracción y marcada disminución de volumen de los lóbulos inferiores. Nódulo de 8mm de diámetro en segmento apical del lóbulo superior derecho. Nódulo de 6mm de diámetro en segmento lateral basal del lóbulo inferior izquierdo. Ambos ya visibles en tomografía computada previa y sin cambios Suturas metálicas post biopsia en lobulo medio y lobulo inferior derecho. No se observa derrame pleural. No se observa linfonodos mediastínicos aumentados de tamaño. Corazón de tamaño normal. Dilatación esofágica Estructura ósea sin alteraciones

IMPRESIÓN:
Enfermedad pulmonar difusa con elementos de fibrosis. Puede corresponder a neumonia intersticial usual o neumonia intersticial no especifica variedad fibrosa. Nódulos pulmonares estables en tamaño en 9 años, lo que constituye signo de benignidad.